TOMOGRAFÍA COMPUTADA DE TÓRAX
DESCRIPCIÓN DE HALLAZGOS: Tráquea y bronquios principales permeables y de calibre normal, con leve engrosamiento de paredes bronquiales en los lóbulos inferiores, hallazgo inespecífico. No se observan focos de condensación ni nódulos pulmonares. Grandes vasos de configuración y calibre conservado. Ateromatosis aórtica. Corazón de tamaño en límite normal. No se observan linfonodos hiliares o mediastínicos aumentados de tamaño. La evaluación del territorio vascular pulmonar no demuestra defectos de llene que sugieran tromboembolismo actual. Superficies pleurales normales. Glándulas suprarrenales sin alteración.
IMPRESIÓN DIAGNÓSTICA: Examen sin hallazgos sugerentes de neoplasia intratorácica. Ateromatosis aórtica.